Tomografía computada de tórax
Hallazgos: Arbol traqueobronquial permeable. Se identifican defectos de llene arteriales compatibles con tromboembolismo pulmonar a nivel de tronco principal de arteria pulmonar derecha, con extensión a ramas para segmentos lobares superiores, lóbulo medio y segmentos basales. A izquierda, trombo en arteria pulmonar principal, con extensión a segmentos lobares superiores, lingula y segmentos basales. El tronco de la arteria pulmonar mide 27 mm. Corazón aumentado de tamaño a expensas de cavidades derechas. Relación VD/VI mayor a 1. No se identifica derrame pericardico. No se observan adenopatías mediastínicos. En el parénquima pulmonar se identifica una lesión parcialmente quística parcialmente ocupada por material con densidad líquida de 27 mm de diámetro mayor, en el segmento basal lateral del lóbulo inferior derecho, que se relaciona con un bronquio del segmento basal lateral. No se identifican signos de condensación ni nódulos. Atelectasias lineales subsegmentarias bilaterales. No se observa derrame pleural ni neumotórax. Hernia hiatal con ascenso de parte del fondo y cuerpo gástrico, sin signos de complicación actual. Nódulos tiroideos derechos de hasta 15 mm. Quiste radicular superior izquierdo.
Impresión: Tromboembolismo pulmonar multisegmentario bilateral, con signos de sobrecarga ventricular derecha. Probable bronquiectasia quistica basal derecha, parcialmente ocupada por material de aspecto mucoso. Hernia hiatal sin signos de complicación actual.